Hallazgos: Árbol tráqueo bronquial principal permeable, de calibre normal. Pulmones adecuadamente insuflados, sin imágenes de condensación ni nódulos sospechosos. Discreto patrón reticular periférico en el LM, con mayor probabilidad secundario a radioterapia Superficies pleurales y pericardio sin alteraciones. Corazón de tamaño normal. Grandes vasos mediastínicos de trayecto y calibre normales. No se observan linfonodos mediastínicos aumentados de tamaño. Esqueleto torácico sin lesiones traumáticas ni infiltrativas evidentes. Cambios quirúrgicos en la región mamaria derecha.
Impresión diagnóstica: Examen sin hallazgos sugerentes de diseminación en el tórax.